TC de tórax

Hallazgos:
Vía aérea principal permeable. No se identifica focos de condensación ni nódulos sospechosos. Opacidades reticulares bilaterales subpleurales de predominio basal, mayor a derecha, no estaban presentes en examen de 2016. No se observa derrame pleural ni pericárdico. Adenopatía paracardíaca derecha de 15 mm, que previamente medía 10 mm. Grandes vasos mediastínicos de trayecto y calibre normal. Ateromatosis cálcica de la aorta y vasos supraaórticos. Corazón de tamaño normal, con ateromatosis cálcica coronaria. No se identifica lesiones óseas traumáticas ni destructivas en el esqueleto torácico. Cambios degenerativos de la columna dorsal y osificación del ligamento longitudinal anterior vertebral, puede corresponder a hiperostosis idiopática difusa (DISH). Aumento de tamaño en glándula tiroides, con nódulos hipodensos bilaterales. Hepatomegalia y varias lesiones focales hepáticas, concordantes con el antecedente clínico. Nódulos hipodensos renales izquierdos de aspecto quístico.

Impresión diagnóstica:
Adenopatía paracardíaca derecha, de mayor tamaño. Signos de enfermedad pulmonar intersticial leve, con patrón indeterminado. Ateromatosis aortocoronaria. Bocio nodular.